Informe de TC de tórax

Hallazgos:
Estudio técnicamente adecuado, lográndose una buena opacificación de la arteria pulmonar y sus ramas. No se identifica defectos endoluminales en el árbol arterial pulmonar sugerentes de trombos. El tronco de la arteria pulmonar mide 26 mm. Corazón de tamaño normal, con índice de relación VD/VI < 1. Calcificaciones valvulares aórticas. Resto de grandes vasos mediastínicos de calibre y trayecto normales. Calcificaciones parietales de aorta y troncos supraaórticos. Catéter venoso central derecho con extremo distal a nivel de vena cava superior. Leve derrame pleural derecho, de menor cuantía respecto a estudio previo, con extremo distal de catéter doble J en su interior. Moderado derrame pleural a izquierda, de mayor cuantía respecto a estudio previo, con algunos signos de loculación. Pericadio sin alteraciones. Árbol tráqueo-bronquial principal permeable, se ha retirado tubo endotraqueal. Atelectasia del lóbulo inferior izquierdo y segmentos basales posterior y lateral del lóbulo inferior derecho. Persisten los focos de relleno alveolar y vidrio esmerilado bilaterales mayor a izquierda, predominantemente periféricos, los que se observan de menor número y extensión respecto de estudio previo, el mayor de ellos se ubica en el segmento ápico posterior del LSI. Sonda enteral con extremo distal en estómago. Resto sin cambio significativos.

Impresión diagnóstica:
Estudio sin evidencias actuales de tromboembolismo pulmonar. Focos de relleno alveolar y vidrio esmerilado de menor cuantía y extensión respecto a estudio previo. Moderado derrame pleural izquierdo de mayor cuantía respecto a estudio previo, con algunos signos de loculación. Leve derrame pleural derecho, de menor cuantía respecto a estudio previo. Resto sin cambios significativos.